Descripción de hallazgos: Tráquea y bronquios principales permeables, con escasas secreciones en la tráquea distal. Persiste sin cambios significativos la extensión de la fibrosis pulmonar y el contenido nodular en algunos quistes basales bilaterales descritos en exámenes previos. Se aprecia mayor engrosamiento parietal de los quistes de forma bilateral, alguno de los cuales presentan contenido formando niveles líquido-aire. Foco de condensación del lóbulo inferior izquierdo. Sin derrame pleural ni pericárdico. Corazón de tamaño normal. Grandes vasos mediastínicos de calibre y trayecto conservado. Calcificaciones aortocoronarias. Linfonodos mediastínicos menores de 10 mm. Cambios degenerativos de la columna dorsal y acuñamiento anterior del cuerpo vertebral de T11 sin variaciones.
Impresión: Fibrosis pulmonar patrón UIP, de similar extensión al comparar con estudio previo. Pequeño foco de condensación en el lóbulo inferior izquierdo. El contenido y engrosamiento de la pared de los quistes en las bases pulmonares impresionan estar en contexto de cuadro inflamatorio - infeccioso. Restantes hallazgos descritos sin cambios significativos en relación a estudio previo.